TC de tórax
Hallazgos. Disminución de volumen del pulmón derecho. Secundario a la presencia de moderado derrame pleural ipsilateral con consolidaciones en ambos lóbulos inferiores y lóbulo superior derecho. Leve derrame pleural izquierdo. Corazón de tamaño normal. Mínimo derrame pericárdico. Ateromatosis aórtica incipiente. Calcificaciones de la pared de la vesícula biliar, asociado colelitiasis.
Impresión diagnóstica: Moderado derrame pleural derecho con disminución de volumen del pulmón ipsilateral. Consolidaciones del lóbulo superior derecho y de ambos lóbulos inferiores. Leve derrame pleural izquierdo. Colelitiasis, calcificaciones de la pared de la vesícula biliar.